Tomografía computada de tórax
Hallazgos: Examen técnicamente adecuado, con buena opacificación de la arteria pulmonar y sus ramas. Defectos de llene centrales compatibles con trombos agudos en ramas para el segmento apical del LSD. También se identifican algunos defectos de llene lineales en segmento anterior y basal posterior del LID, sugerentes de trombos antiguos. Tronco de la arteria pulmonar de 22 mm de diámetro. Cámaras cardiacas de tamaño conservado, con relación VD/VI < 1. Grandes vasos mediastínicos sin alteraciones. No se observan linfonodos mediastínicos aumentados de tamaño. Superficies pleurales y pericardio sin alteraciones. Árbol traqueo-bronquial principal permeable. Leve enfisema centrolobulillar y paraseptal, de predominio en lóbulos superiores. Patrón de atenuación en mosaico, con disminución del número de estructuras vasculares en las áreas de pulmonares hipodensas. No se observan imágenes de condensación ni nódulos. Esqueleto torácico sin lesiones traumáticas ni infiltrativas evidentes.
Impresión: Tromboembolismo pulmonar agudo segmentario, sin signos de sobrecarga ventricular derecha. Patrón de atenuación en mosaico, asociado a defectos de llene lineales, que pueden estar en contexto de TEP crónico. Enfisema pulmonar.